Hallazgos: Árbol tráqueo-bronquial principal permeable. No se observa imágenes de condensación. Nódulo pulmonar sólido de 7 mm en el segmento anterior del lóbulo superior derecho (imagen 82). Nódulo pulmonar de 3 mm en el segmento medial del lóbulo medio y apicoposterior del LSI (imagen 99 y 67 respectivamente). No se observa derrame pleural ni neumotórax. Grandes vasos mediastínicos de trayecto y calibre normales. Corazón de tamaño normal. No se observa linfonodos mediastínicos aumentados de tamaño.
Impresión: Nódulos pulmonares bilaterales de naturaleza indeterminada.